Informe de TC de tórax

Hallazgos:
Vía aérea principal permeable. Leve ascenso de la cúpula frénica izquierda. Enfisema paraseptal sustancial bilateral y centrolobulillar moderado. Focos de vidrio esmerilado periféricos que comprometen todos los lóbulos pulmonares, con predominio a derecha, se acompañan de algunas bandas parenquimatosas paralelas a la pleura, sin imágenes de condensación. Nódulo sólido de contornos lobulados en el segmento posterior del lóbulo superior derecho de 21 x 15 mm, asociado a retracción del parénquima adyacente y pequeños nódulos satélite. Nódulo sólido de 8 mm en el segmento medial del lóbulo medio (277). No se observa neumotórax ni derrame pleural. Pequeña hipertrofia de tejido adiposo y extrapleural en el lóbulo superior izquierdo. Grandes vasos mediastínicos de calibre normal. Calcificaciones parietales aórticas. Corazón de tamaño discretamente aumentado por dilatación del VI. No se observa derrame pericárdico. Calcificaciones en arterias coronarias. Marcapasos en región pectoral izquierda, con extremos de electrodos en orejuela derecha y tercio apical del VD. Linfonodo hiliar derecho de 11 mm. Sin lesiones óseas de carácter agresivo. Nódulo hipodenso en 21 mm en el segmento hepático VII y nódulos hipodensos de hasta 22 mm renales izquierdos, posiblemente quistes. Nódulo con calcificación periférica y densidad líquida adyacente al peritoneo en el flanco izquierdo, de aspecto no agresivo.

Impresión:
Neumonía multifocal altamente sugerente de Covid 19. Enfisema pulmonar. Nódulos pulmonares derechos de naturaleza indeterminada, con nódulo de mayor tamaño en el lóbulo superior. Adenopatía hiliar derecha. Ateromatosis aortocoronaria.